Hallazgos: Árbol traqueo-bronquial principal permeable. No se observan condensaciones ni nódulos pulmonares. Superficies pleurales y pericardio sin alteraciones. Corazón de tamaño normal. Grandes vasos mediastinicos de calibre y trayecto normales. Linfonodos mediastinicos menores de 10 mm de diámetro. Espondilosis dorsal, resto del esqueleto torácico sin lesiones. No se visualiza glándula tiroides.
Impresión: Examen sin signos de diseminación torácica.